Hallazgos:
Tráquea y bronquios principales permeables. No se observan focos de condensación. Atelectasias parciales pasivas del lóbulo inferior izquierdo, de la língula- lóbulo superior izquierdo y del lóbulo medio. Nódulo solido de 23 mm de diámetro mayor del segmento basal medial izquierdo, circunscrito, hipodenso, que realza con el medio de contraste,. Derrame pleural loculado, con densidad liquida, de leve cuantía, en relación al lóbulo medio. No se observa engrosamiento pleural. Corazón de tamaño normal. Extensa masa mediastínica que mide 182 x 157 x 122 mm en sus diámetros principales. Presenta densidad heterogénea, con áreas con densidad de partes blandas, se encuentra centrada en el mediastino anterosuperior y borra los planos grasos del mediastino medio. Frente a la administración de contraste la lesión presenta escaso realce , con áreas no captantes , que podrían corresponder a necrosis focal. La masa contacta ampliamente el pericardio anterosuperior e incluso se extiende a la grasa epicárdica. La masa engloba la vena cava superior, estenosando parcialmente su lumen, además rodea completamente la aorta ascendente, el arco aórtico y los orígenes de los troncos arteriales supraaórticos. Además rodea parcialmente al tronco común de la arteria pulmonar y contacta ambas arterias pulmonares principales. Tronco de la arteria pulmonar, aorta ascendente, cayado y descendente de calibre conservado, permeables. No se logra identificar linfonodos mediastínicos aumentado de tamaño. Esqueleto torácico sin lesiones traumáticas ni sustitutivas.

Impresión diagnóstica:
Extensa masa de mediastino anterior con las características descritas. Considerar como primera posibilidad linfoma, dentro de otros diagnósticos diferenciales. Nódulo sólido del lóbulo inferior del pulmón izquierdo sospechoso de malignidad. Derrame pleural loculado derecho de leve cuantía. Estenosis de la vena cava superior. Extensas atelectasias pasivas en las localizaciones descritas.